Informe de TC de tórax

Descripción de hallazgos:
Árbol traqueo bronquial principal permeable. Parénquima pulmonar no presenta condensaciones. Persisten los nódulos sólidos de 4 mm en el segmento superior del lóbulo inferior derecho (imagen 155), de 5 mm en el segmento basal del LID (imagen 214) y de 3 mm del segmento basal lateral del LII (imagen 209). Superficie pleural y pericárdica sin alteraciones. Grandes vasos mediastínicos de calibre y trayecto conservados. Corazón de tamaño normal. No se observa linfonodos mediastínicos aumentados de tamaño. Esqueleto torácico sin lesiones infiltrativas evidentes.

Impresión:
Control de nódulos pulmonares, inespecíficos, estables.